Hallazgos:
Vía aérea principal permeable. Engrosamiento difuso de las paredes bronquiales. Ha aparecido un nódulo sólido en el segmento lateral del LM de 7 mm (imagen 198/286). Persisten los dos pequeños nódulos pulmonares en el segmento basal anteromedial del lóbulo inferior izquierdo y en el lóbulo superior izquierdo descritos previamente, sin cambios. También han aparecido algunas opacidades nodulares sólidas y subsólidas centrolobulillares en el segmento posterior del lóbulo superior derecho. No se observa focos de consolidación, derrame pleural ni neumotórax. Leve enfisema pulmonar centrolobulillar y paraseptal. Bula subpleural en segmento anterior del LSI estable. Dilatación del arco aórtico. Ya no es visible imagen lineal hipodensa en la vena innominada. Dilatación del arco aórtico, estable. Corazón de tamaño normal. Ateromatosis parcialmente calcificada aortica y en arterias coronarias. Ectasia de arterias coronarias, especialmente de la CD. No se observa adenopatías mediastínicas. Pequeñas imágenes osteolíticas con destrucción de la cortical en arcos costales bilaterales, destacando las del tercer arco anterior derecho y del octavo arco posterior izquierdo. Leve reacción perióstica en el quinto arco costal anterior izquierdo.

Impresión:
Nódulo sólido del lóbulo medio, no presente en examen previo. Pequeños nódulos centrolobulillares en el lóbulo superior derecho, posiblemente de origen inflamatorio. Enfisema pulmonar leve. Tenues imágenes osteolíticas en arcos costales bilaterales, que pueden ser origen secundario. Resto del examen sin cambios significativos.